TC DE TÓRAX

HALLAZGOS:
Árbol tráqueo-bronquial principal permeable. Finas opacidades reticulares subpleurales bilaterales, inespecíficas. Atelectasias subsegmentarias en la língula, LM y en el segmento anterior del LSD. Pequeño nódulo de 3mm en el segmento apical del LSD (imagen 39). Nódulo calcificado en el segmento apicoposterior del LSI, benigno. No se observa derrame pleural. Pericardio fino. Corazón de tamaño normal. Grandes vasos mediastínicos de trayecto y calibre normales. Placas calcificadas aórticas y calcificaciones en el plano valvular aórtico. Linfonodos mediastínicos menores de 10mm, algunos calcificados. Esqueleto torácico sin lesiones óseas traumáticas ni infiltrativas evidentes. Nódulo tiroideo izquierdo de 10mm.

IMPRESIÓN:
Pequeño nódulo del LSD, inespecífico. Nódulo tiroideo izquierdo.